Informe de TC de tórax
Hallazgos: Árbol traqueo bronquial principal permeable. En el segmento apicoposterior del lobulo superior izquierdo y segmento medial del lobulo medio se observan nódulos adosados a la cisura pleural, de 3 mm y 6 mm respectivamente, de aspecto benigno. Bandas atelectásicas subsegmentarias en los lóbulos inferiores. No se observa derrame pleural. Estructuras vasculares mediastínicas sin alteraciones, salvo algunas placas calcificadas en las paredes aórticas. Cámaras cardíacas de tamaño normal. No se observa linfonodos mediastínicos aumentados de tamaño. No se observa derrame pleural. Moderada cantidad de líquido libre intraperitoneal, perihepático y periesplénico.